TC DE TÓRAX

DESCRIPCIÓN DE HALLAZGOS:
Vía aérea principal permeable. Marcada progresión de las áreas peribroncovasculares bilaterales de densidad en vidrio esmerilado, de predominio apical, en donde confluyen conformando focos de condensación irregular, asociados a múltiples septos engrosados. Bandas parenquimatosas densas en LII. Aumento del derrame pleural bilateral, mayor a izquierda y con signos de tabicación parietal e intracisural a derecha. Grandes vasos mediastínicos de calibre conservado. El tronco de la arteria pulmonar mide 27mm. Corazón de tamaño aumentado, con crecimiento del ventrículo izquierdo. Leve cantidad de líquido pericárdico sin cambios. Linfonodos axilares, supraclaviculares y mediastínicos de hasta 15 mm sin cambios significativos. Reservorio de quimioterapia en región pectoral superior izquierda, con extremo de catéter en vena innominada. Resto del examen no muestra cambios respecto a estudio anterior.

IMPRESIÓN:
Progresión de las opacidades pulmonares en vidrio esmerilado, con aparición de focos de relleno alveolar bilateral. Aumento del derrame pleural bilateral.